TC de tórax

Hallazgos:
Árbol tráqueo bronquial principal permeable. No se observan focos de condensación ni nódulos de aspecto sospechoso. Pequeño nódulo de 4 mm en el segmento basal lateral del lóbulo inferior izquierdo, en retrospectiva estable desde TC de abdomen del 2011. Imagen quística de 7 mm, basal izquierda. No se observa derrame pleural ni pericárdico. Vasos mediastínicos de calibre noirmal. No se observa linfonodos mediastínicos aumentados de tamaño. Cámaras cardíacas de tamaño normal. Esqueleto óseo sin alteraciones relevantes.

Impresión:
Pequeño nódulo basal izquierdo benigno.